Tomografía computada de tórax
Antecedentes clínicos: Adenopatías cervicales. Adecuada insuflación pulmonar. Cáncer medular más cáncer papilar tiroides operado 2016.
Descripción de hallazgos: Vía aérea central principal permeable. No se identifican focos de condensación ni nódulos sospechosos mayores de 3 mm. Pequeño nódulo subpleural en lóbulo superior izquierdo de 5 mm, con calcificación central, posiblemente benigno. Corazón de tamaño normal. Superficies pleurales y pericardio sin alteraciones. Grandes vasos mediastínicos de calibre y trayecto conservados. No identifico adenopatías mediastínicas ni axilares. Esqueleto torácico sin lesiones agresivas evidentes.
Impresión diagnóstica: Examen sin evidencia de diseminación de primario conocido. Resto del estudio sin hallazgos patológicos significativos.